Tomografía computada de tórax
Hallazgos: Árbol traqueo-bronquial principal permeable. No se observa focos de condensación. Bandas atelectásicas de predominio en segmentos posteriores de ambos lóbulos inferiores. Se observan dos pequeños nódulos calcificados uno en ambos lóbulos inferiores (imagen 120 y 214, serie 1) de hasta 2 mm. No se observa derrame pleural ni neumotórax. Superficies pleurales y pericardio sin alteraciones. Corazón de tamaño conservado. Grandes vasos mediastínicos de calibre y trayecto conservados, con calcificaciones parietales en el cayado aórtico y coronarias. No se observan linfonodos mediastínicos mayores de 10 mm. Tiroidectomía parcial. Esqueleto torácico sin lesiones traumáticas ni infiltrativas evidentes. Hipercifosis y espondilosis dorsal.
Impresión: Examen sin evidencias de diseminación torácica de primario conocido.